TC de tórax

Hallazgos:
Árbol traqueo-bronquial principal permeable. No se observan focos de condensación ni nódulos de carácter sospechoso. Atelectasias subsegmentarias en la base izquierda. Superficies pleurales y pericárdica sin alteraciones. Corazón de tamaño normal. Grandes vasos mediastínicos de calibre y trayecto normales. No se observan linfonodos mediastínicos aumentados de tamaño. Esqueleto torácico sin lesiones traumáticas ni infiltrativas evidentes. En los cortes del hemiabdomen superior se observa una lesión focal hepática con hiperrealce arterial de 20 mm en el segmento IV a.

Impresión:
TC de tórax sin hallazgos de significado patológico.